Tomografía computada de tórax

Hallazgos:
Vía aérea principal permeable. Bronquiectasias, atelectasia parcial de los lóbulos superior derecho y medio, y calcificaciones, de aspecto secuelar. Pequeños focos de condensación y opacidades en vidrio esmerilado en los segmentos basales de los lóbulos inferiores, de predominio izquierdo. Dos nódulos cisurales derechos de hasta 9 mm (imágenes 189 y 196). Quiste de 13 mm en el segmento basal medial del lóbulo infeior derecho. No se observa derrame pleural ni pericárdico. Corazón levemente aumentado de tamaño. Grandes vasos mediastínicos permeables y de calibre normal. Ateromatosis aórtica, con trombo mural de 5 mm en la porción descendente, y de vasos supraáorticos. Discreta dilatación de arteria bronquial derecha de hasta 3 mm. Menor calibre del aspecto distal de la vena yugular interna derecha, posiblemente secundario a trombosis antigua. Adenopatía hiliar izquierda 10 mm. No se identifica lesiones óseas de aspecto agresivo. Fracturas antiguas de la tercera, quinta y sexta costillas derechas, y sexta a la novena costillas izquierdas. Tiroides aumentada de tamaño, con nódulos bilaterales de hasta 24 mm a derecha.

Impresión:
Ocupación del espacio aéreo en los lóbulos inferiores, posiblemente de origen infeccioso. Atelectasia parcial de los lóbulos superior derecho y medio asociado a bronquiectasias, de aspecto secuelar. Nódulos cisurales derechos, pueden corresponder a linfonodos intrapulmonares. Cardiomegalia leve. Adenopatía hiliar izquierda. Signos sugerentes de trombosis antigua del aspecto distal de la vena yugular interna derecha. Bocio nodular. Ateromatosis aórtica, con pequeño trombo mural en la porción descendente, y de vasos supraaórticos